TC de tórax

Hallazgos:
Severa escoliosis en decúbito de convexidad derecha, determina alteración de la morfología de la caja torácica, e importante disminución de volumen del LID que se observa parcialmente colapsado. Árbol traqueobronquial principal permeable. Tubo endotraqueal ubicado a 23 mm de la carina. Escasas secreciones alrededor del tubo y en bronquio fuente derecho. Ocupación parcial de los bronquios distales del LID, lo que puede guardar relación con evento de aspiración. Condensación de los segmentos superior, basal anterior, medial y posterior del LID con tenue vidrio esmerilado adyacente. Atelectasias subsegmentarias en ambos lóbulos inferiores y língula. La aorta mide hasta 42 mm a nivel de los senos de valsalva. Ateromatosis cálcica aórtica y de vasos supra aórticos. Corazón de tamaño normal. Calcificaciones coronarias. Líquido pericárdico laminar. Linfonodo hiliar izquierdo de 7 mm. No se observan linfonodos mediastínicos aumentados de tamaño. Linfonodos cervicales bilaterales de hasta 14 mm. Vía venosa central yugular izquierda con extremo distal ubicado en vena cava superior. Sonda enteral con extremo distal en primera porción del duodeno. No se observan lesiones traumáticas ni destructivas.

Impresión diagnóstica:
Ocupación parcial de los bronquios del LID asociado a atelectasia distal, lo que puede guardar relación con fenómenos de aspiración, y con alteración de la morfología de caja torácica secundaria a escoliosis severa. Ateromatosis coronaria.